INFORME DE TC DE TÓRAX
DESCRIPCIÓN DE HALLAZGOS: Vía aérea principal permeable. Tubo traqueal con extremo distal a 23 mm de la carina. Artefacto por movimiento respiratorio y adquisición en espiración. Atelectasia casi completa del lóbulo inferior derecho y parcial del lóbulo inferior izquierdo. No se observa nódulos pulmonares sospechosos en los segmentos valorables del pulmón. Leve derrame pleural derecho y laminar izquierdo. No se observa neumotórax. Grandes vasos mediastínicos de calibre conservado. Catéter yugular derecho con extremo distal en aurícula derecha. Corazón de tamaño normal. No se observa derrame pericárdico. No se identifica adenopatías mediastínicas. Glándula tiroides heterogénea. Sonda enteral con extremo distal en estómago. No se observa lesiones óseas traumáticas o infiltrativas. Dos nódulos suprarrenales izquierdos con características de adenoma, el mayor de 26 mm.
IMPRESIÓN: Atelectasia de lóbulos inferiores. Leve derrame pleural derecho y laminar izquierdo.